Tomografía computada de tórax
Hallazgos: Vía aérea principal permeable, con escasas secreciones mucosas. Disminución global de volumen del lóbulo inferior derecho y atelectasias subsegmentarias bibasales. No se observa focos de condensación ni nódulos pulmonares mayores de 6 mm. Derrame pleural marginal bilateral. Corazón de tamaño normal. Grandes vasos mediastínicos de trayecto y calibre conservados. Catéter yugular derecho con extremo distal en vena cava superior. Catéter yugular izquierdo con extremo distal en tronco braquiocefálico. No se identifica linfonodos mediastínicos aumentados de tamaño. Esqueleto torácico sin lesiones infiltrativas.
Impresión: Atelectasias bibasales. Derrame pleural marginal bilateral.